Informe de TC de tórax

Hallazgos:
Arbol tráqueo bronquial principal permeable. Pequeño traqueocele. Pulmones adecuadamente insuflados, sin focos de condensación. Nódulo sólido de aspecto poligonal de 6 mm., asociado a bandas lineales de aspecto cicatricial en la región apical derecha. No se visualizan otros nódulos mayores a 5 mm. Superficies pleurales sin alteraciones. Corazón de tamaño normal. Pericardio sin alteraciones. Grandes vasos mediastínicos de trayecto y calibre conservado. No se observa linfonodos mediastínicos aumentados de tamaño. Esqueleto torácico sin alteraciones. Bocio multinodular con nódulo dominante a derecha de 23 mm. Pequeña hernia hiatal por deslizamiento.

Impresión:
Nódulo pulmonar de aspecto poligonal apical derecho estable. Bocio multinodular. Pequeña hernia hiatal por deslizamiento.